TOMOGRAFÍA COMPUTADA DE TÓRAX

HALLAZGOS:
Vía aérea principal permeable, con engrosamiento difuso de las paredes. No se observa focos de condensación. Moderado enfisema pulmonar de predominio centrolobulillar. Patrón de atenuación en mosaico pulmonar bilateral, con leve acentuación en adquisiciones en espiración. Nódulos sólidos pulmonares bilaterales de distribución aleatoria, el de mayor tamaño en el segmento basal posterior del lóbulo inferior izquierdo, mide 7 mm (imagen 195), particularmente este último no es comparable debido a que el parénquima se encontraba atelectásico en el examen previo. Algunas imágenes lineales e reticulares subpleurales bibasales, que persisten en adquisición en prono. No se observa panalización. Bandas atelectásicas en lóbulo medio y língula. No se observa derrame pleural. Grandes vasos del mediastino permeables y de calibre conservado. Placas de ateroma parietales parcialmente calcificadas aórticas. Corazón aumentado de tamaño, destacando crecimiento de la aurícula izquierda. Calcificaciones coronarias. No se observa derrame pericárdico. Linfonodos mediastínicos prevasculares izquierdos, subaórticos y paratraqueales inferiores izquierdos levemente aumentados de tamaño hasta 12 mm, presentes en examen previo. Esqueleto torácico sin lesiones infiltrativas.

IMPRESIÓN:
Enfisema pulmonar moderado y escasos signos de enfermedad pulmonar intersticial. Signos de bronquiolitis constrictiva. Nódulos pulmonares bilaterales de naturaleza indeterminada. Adenopatías mediastínicas, inespecíficas. Cardiomegalia. Ateromatosis aortocoronaria.